TOMOGRAFÍA COMPUTADA DE TÓRAX
HALLAZGOS: Árbol traqueo-bronquial principal permeable. Pulmones sin imágenes de condensación. No se observa nódulos pulmonares sospechosos. Superficies pleurales y pericardio sin alteraciones Corazón de tamaño normal. Vena yugular interna izquierda presenta un segmento de disminución de calibre, compatible con trombosis crónica. Importante disminución de calibre de arteria subclavia izquierda, sin poder evaluar flujo distal por limitaciones técnicas. Resto de los grandes vasos mediastínicos de trayecto y calibre normales. No se observa linfonodos mediastínicos aumentados de tamaño. Tejido con densidad de partes blandas en mediastino anterior, sugerente de remanente timico. Múltiples imágenes hipodensas vertebrales, de aspecto no agresivo, sin cambios respecto a estudio previo. Signos de reconstrucción mamaria derecha con injerto graso. Aumento de densidad periinjerto puede corresponder a cambios post-actínicos o post-quirúrgicos. Catéter con reservorio presenta extremo distal en vena cava superior.
IMPRESIÓN: Signos de trombosis crónica de vena yugular interna izquierda.